TC de tórax
Descripción de hallazgos: Artefacto de movimiento respiratorio. Tubo endotraqueal a 34 mm de la carina, Árbol traqueo-bronquial principal permeable. Los focos de condensación de los segmentos basales del lóbulo inferior izquierdo, lóbulo inferior derecho y segmento posterior del lóbulo superior derecho han aumentado de tamaño. Pleura sin alteraciones. Corazón de tamaño normal. Pericardio sin alteraciones. Grandes vasos mediastínicos de trayecto y calibre normales. Ateromatosis aorto-coronaria. No se observan linfonodos mediastínicos aumentados de tamaño. Múltiples fracturas costales no desplazadas de arcos anteriores bilaterales. Sonda enteral avanzada hasta estómago. Catéter yugular derecho con extremo en vena cava superior.
Impresión diagnóstica: Mayor tamaño de los focos de condensación de predominio basal bilateral. Fracturas costales no desplazadas.